TC DE TÓRAX
HALLAZGOS: Árbol traqueo-bronquial principal permeable. Pequeña imagen nodular en la pared anterior del tercio superior de la tráquea de 3 mm, inespecífica, puede corresponder a secreción. No se observa focos de condensación. Nódulos del lóbulo superior derecho, el apical mide 9 mm previamente 5 mm (imagen 63), el del segmento anterior mide 20 mm, previamente 11 mm (imagen 87), otro de 4 mm previamente 1 mm (imagen 147). el del segmento posterior mide 14 mm, previamente 12 mm (imagen 104). En el lóbulo medio un nuevo nódulo de 3 mm (imagen 155). En el lóbulo inferior izquierdo han aparecido dos nuevos nódulos de 6 mm (imagen 234) y otro de 3 mm (imagen 199). Los nódulos en control actualmente miden 18 mm previamente 11 mm (imagen 244) y otro de 13 mm previamente 4 mm (imagen 205). En la língula se identifica dos nuevos nódulos de 7 mm (imagen 157) y de 6 mm (imagen 203), el otro en control actualmente mide 11 mm, previamente 5 mm (imagen 227). En el lóbulo superior izquierdo nódulo de 3 mm previamente 1 mm (imagen 92), otro de 4 mm previamente 2 mm (imagen 69). Superficies pleurales y pericardio sin alteraciones. Corazón de tamaño normal. Grandes vasos mediastínicos de calibre y trayecto habituales. Placas de ateroma calcificadas en el arco aórtico. Adenopatía subcarinal de 21 mm, previamente 9 mm y paratraqueal inferior derecha de 11 mm, previamente no visualizada. Esqueleto torácico sin lesiones infiltrativas. Reservorio de quimioterapia en región pectoral izquierda con catéter con extremo distal en vena cava superior. Nódulo tiroideo derecho sin cambios (4 mm).
IMPRESIÓN: Nódulos pulmonares bilaterales y adenopatías mediastínicas compatibles con implantes secundarios, de mayor tamaño y número. Resto sin cambios.